Descripción de hallazgos:
Árbol traqueo bronquial principal permeable, engrosamiento de las paredes bronquiales. En lóbulo superior izquierdo se identifican 4 nódulos de 2 mm (imagen 47), de 4 mm (imagen 55) y los últimos dos de base pleural, de 2mm (imagen 55) y de 12 mm (imagen 88). Pequeño nódulo de 3 mm en el segmento basal lateral del lóbulo inferior derecho (imagen 85). Atelectasias bibasales. No se observa focos de condensación. Corazón aumentado de tamaño, principalmente por crecimiento de la aurícula izquierda, sin derrame pericárdico significativo. Calcificación del anillo mitral. Ateromatosis cálcica de arterias coronarias. Dilatación del tronco de la arteria pulmonar, mide 37 mm. Ateromatosis aórtica y de vasos supraaórticos. No se observa linfonodos mediastínicos aumentados de tamaño. Nódulo en el lóbulo tiroideo derecho, de 46 mm, con calcificaciones intralesionales, que se extiende al mediastino superior. No se observa lesiones óseas traumáticas ni infiltrativas evidentes. Discopatía y espondilosis dorsal multisegmentaria. Quistes parapiélico y cortical renal derecho, sin cambios significativos.

Impresión:
Nódulos pulmonares bilaterales de naturaleza indeterminada. Dilatación del tronco de la arteria pulmonar que puede traducir hipertensión pulmonar. Cardiomegalia. Ateromatosis aórtica y coronaria. Nódulo tiroideo derecho.